Descripción de hallazgos:
En fase angiográfica no se identifica flap de disección, ulceradas penetrantes, aneurismas ni sangrado activo. Grandes vasos mediastínicos de trayecto y calibre normales. Placas de ateroma mixtas en arco aórtico, aorta descendente y origen de troncos supraaórticos que no determinan estenosis significativas. Tampoco se observan defectos de llene sugerentes de trombos en ramas arteriales principales ni segmentarias evaluables. Calcificaciones en arterias coronarias. Corazón de tamaño normal. No se observa derrame pericárdico. Superficies pleurales sin alteraciones. No se observan adenopatías mediastínicas e hiliares ni axilares. Vía aérea central permeable. No se observan focos de condensación ni nódulos sospechosos. Trazas de enfisema centroacinar. Nódulo tiroideo derecho de 20 mm. Tornillos de anclaje en cabeza humeral derecha. Cambios degenerativos en columna cervical y dorsolumbar. No se observa lesiones óseas infiltrativas.

Impresión:
AngioTC de tórax sin hallazgos patológicos. Ateromatosis aortocoronaria. Nódulo tiroideo derecho.